Hallazgos: Tráquea y bronquios principales de calibre normal, permeables. Opacidades reticulares, bronquiectasias y bronquioloectasias por tracción que se distribuyen en ambos campos, tanto en las regiones peribroncovasculares, la periferia, y compromete tanto lóbulos superiores como inferiores, asociado algunas zonas de atrapamiento aéreo más evidentes en los cortes en espiración. No ha variado significativamente respecto del control previo. No se han agregado áreas de condensación ni lesiones nodulares pulmonares. Corazón de tamaño normal. Calcificación del anillo valvular mitral y aórtico. Arteria pulmonar de calibre normal. Aorta de calibre y trayecto normales, con placas de ateroma calcificada las paredes. Vena cava superior y tronco vasculares supraaórticos calibres normales. No se han agregado adenopatías mediastínicas ni axilares. Nódulo de 6 mm prepectoral izquierdo. No ha variado respecto del control previo. Cambios post-quirúrgicos de mastectomía parcial izquierda y vaciamiento axilar. No se han agregado lesiones óseas destructivas. Cambios degenerativos dorsales. Esteatosis hepática difusa.
Impresión: Enfermedad pulmonar intersticial difusa fibrosante, sin variación morfológica significativas respecto a control previo. Esteatosis hepática.